TC de tórax
Hallazgos: Árbol traqueo-bronquial principal permeable. No se observa focos de condensación. Nódulo de bordes irregulares en el segmento apical del lóbulo superior derecho de 4 mm (imagen 50), no visualizado en el estudio previo. Otro nódulo subsólido de 4 mm adyacente a cisura mayor (imagen 126) y otro subsólido subpleural en segmento superior del lóbulo inferior derecho (imagen 142), sin cambios. Pequeños nódulos sólidos de 3 mm en el segmento apical del lóbulo superior derecho (imagen 61 y 53) y otro subpleural de 4 mm en el lóbulo medio (imagen 173), sin cambios. Superficies pleurales sin alteraciones. Leve cardiomegalia. No se observa derrame pericárdico. Grandes vasos mediastínicos de trayecto calibre normales. Placas de ateroma cálcicas en arco aórtico y aorta descendente. No se observa linfonodos mediastínicos, hiliares ni axilares. Tiroides de tamaño aumentado con lesión nodular hipodensa de 9 mm en el lóbulo tiroideo derecho, sin cambios. No se observa lesiones óseas traumáticas ni destructivas. Hernia hiatal por deslizamiento. Nódulo en el plano adiposo subcutáneo de la región dorsal lateral derecha de 11 mm, inespecífico y sin cambios.
Impresión: Pequeño nódulo apical derecho no visualizado en estudio previo. Pequeños nódulos pulmonares bilaterales, estables. Leve cardiomegalia. Ateromatosis aórtica. Bocio y nódulo tiroideo derecho, sin cambios.